TC de tórax

Hallazgos:
Examen técnicamente adecuado, con buena opacificación de la arteria pulmonar y sus ramas. Defecto de llene central en la arteria lobar inferior derecha, que dilata discretamente los vasos y se extiende hacia el segmento proximal de las arterias segmentarías para los segmentos basal superior, medial, anterior y parcialmente para el lateral y posterior. Tronco de la arteria pulmonar de 26 mm de diámetro. Cámaras cardiacas de tamaño conservado, con relación VD/VI < 1. Grandes vasos mediastínicos sin alteraciones. No se observa linfonodos mediastínicos aumentados de tamaño. No hay derrame pericárdico. Derrame pleural laminar bilateral. Árbol traqueo-bronquial principal permeable. Extensas opacidades en vidrio esmerilado parcheadas bilaterales y periféricas más confluentes conformando focos de condensación en el lóbulo medio, língula y los segmentos superiores de los lóbulos inferiores asociado a nódulos centrolobulillares algunos configurando la imagen de “árbol en brote” principalmente en los segmentos basales posteriores. Atelectasias son segmentarias basales. No se observa nódulos pulmonares sospechosos de mayores de 6 mm. Esqueleto torácico sin lesiones infiltrativas evidentes. Nódulo tiroideo izquierdo calcificado de 7 mm. Se visualiza parcialmente un filtro en la vena cava infrarrenal.

Impresión:
Tromboembolismo pulmonar agudo sin signos de sobrecarga ventricular. Focos de condensaciones pulmonares bilaterales. Derrame pleural laminar bilateral. Nódulo tiroideo izquierdo.